TC DE TÓRAX

HALLAZGOS:
Tráquea y bronquios principales permeables. Nódulo espiculado en el segmento anterior del LSI impresiona de leve de tamaño. Medía 23 mm y actualmente mide 20 mm. En el eje axial. Masa del segmento anterior del lóbulo superior derecho, impresiona disminuido de tamaño, actualmente mide 43 x22 mm. Persiste el componente atelectásico adyacente a las lesiones. Nódulo sólido del lóbulo medio, sin cambios. Mide 9 mm (imagen 67). Impresiona leve disminución del engrosamiento nodular cisural a derecha. Ha regresado el derrame pleural. Nódulo del segmento apical derecho es menos evidente que en estudio previo. Corazón y pericardio sin alteraciones. Grandes vasos mediastínicos de trayecto y calibre conservado. No se identifican linfonodos aumentados de tamaño. Persiste la lesiones óseas, actualmente con mayor esclerosis. Nódulos tiroideos sin variaciones.

IMPRESIÓN:
Disminución de tamaño de la masa del LSD y del nódulo superior izquierdo. Regresión del derrame pleural derecho. Leve disminución del engrosamiento nodular pleural derecho. Metástasis óseas.